TC de tórax

Descripción de hallazgos:
Tráquea y bronquios principales permeables y de calibre normal. En el lóbulo inferior izquierdo se observa condensación subpleural de aspecto atelectásico. En el pulmón derecho no se observan focos de condensación. Bandas lineales de aspecto residual en la base derecha. Leve neumotórax izquierdo hacia la región anterior y leve a moderado derrame pleural, este último se ubica principalmente en la región inferior y anterior. Hay un tubo de drenaje pleural que ingresa por la región inferior y se ubica con su extremo en la región media del hemitórax izquierdo, relacionado con el derrame previamente descrito. Grandes vasos de calibre y configuración normal. Ateromatosis aórtica. Corazón de tamaño normal. No se observan linfonodos mediastínicos aumentados de tamaño. Moderado enfisema subcutáneo izquierdo.

Impresión:
Examen sin hallazgos sugerentes de neumonia. Leve a moderado derrame pleural izquierdo. Leve neumotórax izquierdo. Enfisema subcutáneo izquierdo.